Descripción de hallazgos:
Árbol traqueo-bronquial principal permeable. Parénquima: Sin focos de condensación ni nódulos sospechosos. Leve reticulado subpleural basal inespecífico. Pleura: Normal. Grandes vasos mediastínicos de trayecto y calibre normal. Calcificaciones parietales en arco aórtico y aorta descendente. Vía venosa en vena cava superior. Corazón de tamaño normal. Linfonodos: Normales. Esófago: Pequeña hernia hiatal por deslizamiento. Estructura ósea: Cambios degenerativos de columna. Pared torácica: Sin lesiones. Nódulos hipodensos tiroideos bilaterales.

Impresión diagnóstica:
Examen sin evidencia de diseminación torácica de primario conocido. Mínimo retículo pulmonar bilateral sin cambios.